TC de tórax
Descripción de hallazgos: Examen técnicamente limitado por hipoinsuflación pulmonar. Árbol tráqueo-bronquial principal permeable. Dos nódulos sólidos de 4mm en el segmento apical y anterior del lóbulo superior derecho, uno de 3mm en el lóbulo medio y uno subpleural de 6mm en el segmento basal anterior del lóbulo inferior derecho. Patrón micronodular bilateral de distribución perilinfatica. Se observan además imágenes reticulares periféricas basales posteriores de predominio en el lóbulo inferior derecho. No es posible precisar si corresponden a manifestación de patología pulmonar intersticial o solo secundario a hipoinsuflación pulmonar No se observa condensación. No se observa derrame pleural. Grandes vasos mediastínicos de trayecto y calibre normal. No se observa linfonodos mediastínicos aumentados de tamaño. Corazón de tamaño normal.
Impresión: Nódulos pulmonares derechos de naturaleza indeterminada. Patron micronodular de distribución perilinfatica. Puede corresponder a reacción sarcoidea como manifestación paraneoplásica. Parece menos probable una diseminación linfohematógena de su patología de base.